INFORME DE TC DE TÓRAX
DESCRIPCIÓN DE HALLAZGOS: Examen técnicamente adecuado, con buena opacificación de la arteria pulmonar y sus ramas. No se observa defectos de llene en el árbol arterial pulmonar compatibles con trombos. Tronco de la arteria pulmonar de 32 mm de diámetro, sin cambios. Cámaras cardiacas de tamaño conservado, con relación VD/VI < 1. No se observa derrame pericárdico. Resto de los grandes vasos mediastínicos de trayecto y calibre normales. Catéter venoso central periférico derecho con extremo distal en vena cava superior. Adenopatías paratraqueales superiores e inferiores derechas, paraaórticas, subcarinales, paraesofágicas, del ligamento pulmonar e hiliares bilaterales de hasta 12 mm, sin cambios. No se observa derrame pleural ni neumotórax. Árbol traqueo-bronquial principal permeable. El extenso compromiso pulmonar multifocal que afecta a todos los segmentos pulmonares similar en extensión, pero actualmente predominando las condensaciones por sobre las opacidades en vidrio esmerilado. Esqueleto torácico sin lesiones traumáticas ni infiltrativas evidentes.
IMPRESIÓN: Examen sin evidencias de tromboembolismo pulmonar. Aumento del compromiso pulmonar multifocal. Dilatación del tronco de la arteria pulmonar, sin cambios. Adenopatías mediastínicas e hiliares, sin cambios.